Tomografía computada de tórax
Hallazgos: Examen técnicamente adecuado, con buena opacificación de la arteria pulmonar y sus ramas. Defectos de llene centrales, con dilatación secundaria del vaso, compatibles con trombos en la arteria pulmonar derecha que se extiende a las ramas segmentarias para el LSD, LID y segmento lateral del lóbulo medio. Existen otro defectos de llene de las mismas carácterísticas en la arteria pulmonar izquierda que se extienden al segmento apicoposterior del LSI, segmento superior de la língula, y segmentos del LII. El tronco de la arteria pulmonar se encuentras dilatado, mide 35 mm de diámetro, asociado a aumento de la relación VD/VI de 1,2, compatible con sobrecarga ventricular derecha. El resto de los grandes vasos mediastínicos sin alteraciones. No se observan linfonodos mediastínicos aumentados de tamaño. Superficies pleurales y pericardio sin alteraciones. Árbol traqueo-bronquial principal permeable. Pulmones adecuadamente insuflados, sin imágenes de condensación ni nódulos. Esqueleto torácico sin lesiones traumáticas ni infiltrativas evidentes.
Impresión: Tromboembolismo pulmonar bilateral multisegmentario de aspecto agudo, asociado a signos de sobrecarga ventricular derecha.